DESCRIPCIÓN DE HALLAZGOS: Aorta torácica de trayecto y calibre conservado, con placas de ateroma calcificadas en el arco, emergencia de ramas principales y porción descendente. Calcificación en arterias coronarias descendente anterior, circunfleja y coronaria derecha. Tronco de arteria pulmonar y ramas permeables, de calibre conservado, sin defectos de llene sugerentes de tromboembolismo. Corazón de tamaño normal. No se observan adenopatías mediastínicas. Pequeños nódulos calcificados menores a 3 mm en segmento lateral del lóbulo medio derecho y segmento basal posterior del lóbulo inferior izquierdo y dos en segmento ápico posterior del lóbulo superior izquierdo, uno de ellos periferico y otro adosado a la superificie pleural.. No se observan imágenes de relleno alveolar ni derrame pleural ni neumotórax.
IMPRESIÓN: Examen negativo para aneurisma de aorta torácica. Nódulos calcificados pulmonares y nódulo adosado a la superficie pleural de aspecto benigno. Nódulo de aspecto indeterminado en el óbulo superior izquierdo.